HALLAZGOS:
Árbol traqueo-bronquial principal permeable. Moderado enfisema centrolobulillar y paraseptal de predominio apical. No se observan nódulos pulmonares sospechosos, mayores a 3 mm. Superficies pleurales y pericardio sin alteraciones. Corazón de tamaño normal. Grandes vasos mediastínicos de trayecto y calibre normales. Placas ateromatosas con calcificación parietal marginal a nivel de cayado aórtico. Linfonodo calcificado subcarinal Esqueleto torácico sin lesiones.

IMPRESIÓN:
Enfisema pulmonar Nódulos pulmonares sin cambios respecto a examen previo.